Informe de TC de tórax

Hallazgos:
Examen técnicamente adecuado, con buena opacificación de la arteria pulmonar y sus ramas. No se observan defectos de llene en el árbol arterial pulmonar compatibles con trombos. Tronco de la arteria pulmonar de 28 mm de diámetro. Cámaras cardiacas de tamaño conservado, con relación VD/VI < 1. Grandes vasos mediastínicos sin alteraciones. Ateromatosis aórtica. Adenopatías paratraqueal derecha inferior y superior de 10 mm de diámetro en el eje menor, y prevascular de 7 mm. Superficies pleurales y pericardio sin alteraciones. Árbol traqueo-bronquial principal permeable. Aumento de la densidad de las opacidades en vidrio esmerilado. Se ha hecho más evidente el engrosamiento intralobulillar asociado, dando apariencia “en empedrado”. Bandas parenquimatosas subpleurales en ambas bases. El compromiso afecta entre un 40-50% del volumen pulmonar. No se observa aparición de otras opacidades en el parénquima. Esqueleto torácico sin lesiones.

Impresión:
Examen sin evidencias de tromboembolismo pulmonar. Aumento de densidad de las opacidades pulmonares bilaterales.